INFORME DE TC DE TÓRAX
DESCRIPCIÓN DE HALLAZGOS: Árbol tráqueo-bronquial principal permeable. No se observa imágenes de condensación. Enfisema pulmonar centrolobulillar bilateral, algo mayor a derecha. Nódulo pulmonar sólido de 6 mm en segmento anterior del lóbulo superior derecho, sin variaciones significativas de tamaño. Pequeños nódulos pulmonares bilaterales periféricos, algunos de ellos subpleurales, menores de 2 mm. No se observa derrame pleural ni neumotórax. Engrosamiento pleural nodular focal parcialmente calcificado en el lóbulo superior derecho, inespecífico. Grandes vasos mediastínicos de trayecto y calibre normales. Placas de ateroma parcialmente calcificadas aórticas. Corazón de tamaño normal. Calcificaciones en arterias coronarias. No se observa linfonodos mediastínicos aumentados de tamaño. Calcificaciones lineales en la porción declive de la vesícula biliar que pueden corresponder a cálculos o a calcificaciones parietales. Nódulo hipodenso renal derecho de 16 mm, que puede corresponder a quiste.
IMPRESIÓN DIAGNÓSTICA: Nódulo sólido pulmonar derecho estable en tamaño. Pequeños nódulos pulmonares bilaterales de naturaleza indeterminada. Enfisema pulmonar. Ateromatosis cálcica aórtica y de arterias coronarias.